Informe de TC de tórax

Hallazgos:
Árbol traqueo-bronquial principal permeable. No se identifican imágenes de condensación. Nódulo sólido del segmento basal posterior del lóbulo inferior derecho (imagen 188) de similares características respecto a estudio previo, de 5 mm. Signos de bronquiolitis constrictiva en el LII, sin cambios. Superficies pleurales y pericardio sin alteraciones. Corazón de tamaño normal. Grandes vasos mediastínicos de trayecto y calibre normales. No se observan linfonodos mediastínicos aumentados de tamaño. Esófago-entero anastomosis permeable, sin colecciones adyacentes. Lesión ósea de aspecto no agresivo del 9no arco costal posterior derecho, sin cambios. No se identifican lesiones óseas traumáticas.

Impresión:
Examen sin evidencias de diseminación torácica.